Informe de TC de tórax

Hallazgos:
Tráquea y bronquios principales permeables. Engrosamiento difuso de las paredes bronquiales. No se observan focos de condensación en el parénquima pulmonar. Disminución de volumen de los lóbulos inferiores secundarios a atelectasias. Densidades micronodulares centrolobulillares en los lóbulos superiores, mayor a derecha, con algunas pequeñas áreas de opacidad en vidrio esmerilado. Patrón de atenuación en mosaico pulmonar bilateral con zonas de atrapamiento aéreo en adquisiciones en espiración, especialmente en el segmento superior del lóbulo inferior izquierdo. Mínimo enfisema centrolobulillar y paraseptal. Algunos pequeños nódulos pulmonares bilaterales, el mayor de 5 mm en el segmento superior del lóbulo inferior derecho (imagen 136). Pleura y pericardio sin alteraciones. Aumento de tamaño del corazón. Grandes vasos mediastínicos de trayecto normal. Ateromatosis aortocoronaria. Aumento de calibre de la arteria pulmonar y sus ramas principales. El tronco de la arteria pulmonar mide 32 mm. Linfonodos mediastínicos e hiliares menores de 10 mm. No se observa lesiones óseas destructivas. Nódulo hipodenso renal derecho de 13 mm, posiblemente quiste.

Impresión:
Cambios de aspecto inflamatorio bronquial en lóbulos superiores. Algunos signos de bronquiolitis constrictiva. Leve enfisema pulmonar. Pequeños nódulos pulmonares bilaterales de naturaleza indeterminada. Cardiomegalia. Ateromatosis aortocoronaria. Leve dilatación del tronco de la arteria pulmonar.